DESCRIPCIÓN DE HALLAZGOS:
Examen técnicamente adecuado, con buena opacificación de la arteria pulmonar y sus ramas. No se observan defectos de llene en el árbol arterial pulmonar compatibles con trombos. Tronco de la arteria pulmonar de 31 mm de diámetro. Cardiomegalia, con relación VD/VI < 1. Pericardio sin alteraciones Grandes vasos mediastínicos de trayecto y calibre conservados. No se observan linfonodos mediastínicos aumentados de tamaño. Moderado derrame pleural bilateral. Árbol traqueo-bronquial principal permeable. Pulmones sin imágenes de condensación ni nódulos sospechosos. Moderado enfisema centrolobulillar y paraseptal de predominio en lóbulos superiores. Esqueleto torácico sin lesiones.

IMPRESIÓN DIAGNÓSTICA:
Examen sin evidencias de tromboembolismo pulmonar. Cardiomegalia. Signos de hipertensión pulmonar. Moderado derrame pleural bilateral. Moderado enfisema pulmonar.